Informe de TC de tórax
Hallazgos: Examen técnicamente adecuado, con opacificación apropiada de la arteria pulmonar y sus ramas. No se observan defectos de llenado en la circulación arterial pulmonar compatibles con trombos. Tronco de la arteria pulmonar de 24 mm de diámetro. Cámaras cardiacas de tamaño conservado, con relación VD/VI < 1. Dispositivo marcapasos en región pectoral izquierda con extremos distales de electrodos en orejuela y ventrículo derechos. Aorta y vena cava superior de calibre normal. Árbol traqueo-bronquial principal permeable. Se mantiene el enfisema paraseptal sustancial bilateral y centrolobulillar moderado. Focos de vidrio esmerilado periféricos, en todos los lóbulos pulmonares sin variaciones significativas. No han aparecido imágenes de condensación. Nódulo en el segmento posterior del lóbulo superior derecho de 20 x 15 mm (imagen 403), de aspecto lobulado, en algunos cortes ramificado. Su morfología semeja a contenido en vía aérea dilatada y no demuestra evidente captación de medio de contraste. No se observa evidente obstrucción bronquial. Se asocia a pequeños nódulos satélites centrolobulillares. Nódulo sólido de 8 mm en el segmento medial del lóbulo medio (imagen 263), sin cambios. No ha aparecido neumotórax ni derrame pleural. Linfonodos hiliares aumentados de tamaño. Resto del estudio no ofrece nuevos hallazgos relevantes que consignar.
Impresión diagnóstica: Examen sin evidencias de tromboembolismo pulmonar reciente. Neumonía multifocal altamente sugerente de Covid 19, sin variaciones significativas. El nódulo de mayor tamaño del LSD no demuestra captación de contraste y por su morfología puede corresponder a contenido en vía aérea dilatada. Se sugiere control diferido. Resto del estudio sin cambios.